Hallazgos:
Examen técnicamente adecuado, con buena opacificación de la arteria pulmonar y sus ramas. No se observan defectos de llene en el árbol arterial pulmonar compatibles con trombos. Tronco de la arteria pulmonar de 28mm de diámetro. Aumento de tamaño auricular izquierdo. Relación VD/VI < 1. Grandes vasos mediastínicos sin alteraciones. No se observan linfonodos mediastínicos aumentados de tamaño. Superficies pleurales y pericardio sin alteraciones. Árbol traqueo-bronquial principal permeable. Pulmones adecuadamente insuflados, con imagen sólida de márgenes irregulares, de 28mm, adyacente a al menos 3 lesiones quísticas de hasta 18mm, en la periferia del segmento apical derecho. Esqueleto torácico sin lesiones.

Impresión diagnóstica:
Examen sin evidencias de tromboembolismo pulmonar. Aumento de tamaño auricular izquierdo, probablemente secundario a estenosis mitral conocida. Lesion sólido-quística apical derecha, de aspecto cicatricial.